Descripción de hallazgos: Árbol tráqueo-bronquial principal permeable. Pulmones adecuadamente insuflados, sin imágenes de condensación. Opacidad de 4 mm en el segmento apical (imagen 70). En el segmento basal posterior del lóbulo derecho se observan imágenes bronquiales alargadas ramificadas que corresponden a tapones mucosos asociadas a algunas bronquiectasias sin ocupación. Oligohemia periférica secundaria. Superficies pleurales y pericardio sin alteraciones. Corazón de tamaño normal. Grandes vasos mediastínicos de calibre y trayecto normales. Placas aórticas parietales calcificadas. No se observa linfonodos mediastínicos de tamaño aumentado. Esqueleto torácico sin lesiones destructivas.
Impresión: Examen sin hallazgos sugerentes de compromiso infeccioso en el tórax. Bronquiectasias en el LID asociado a tapones mucosos. Ateromatosis aórtica.